TC de tórax

Antecedentes:
Dolor abdominal estudio. Observación obstrucción intestinal.

Descripción de hallazgos:
Tráquea y bronquios principales permeables. Leve engrosamiento bronquial bilateral. Algunos secreciones en tráquea. Pequeño foco de relleno alveolar del lóbulo inferior izquierdo y opacidades nodulares en vidrio esmerilado en lóbulo inferior y lóbulo superior izquierdos de distribución predominante peribronquial. Bandas parenquimatosas de aspecto atelectásico en língula y lóbulo medio, asociadas a leve dilatación bronquial. No se observan nódulos pulmonares sospechosos mayores de 6 mm. Grandes vasos mediastínicos de calibre y trayecto conservados. Placas ateromatosas mixtas aórticas y en arteria subclavia derecha. Como variante la arteria vertebral izquierda nace del arco aórtico. Silueta cardíaca de tamaño normal. Pericardio fino, sin derrame. No se observa derrame pleural. No se identifican adenopatías mediastínicas ni hiliares. Esqueleto torácico sin lesiones agresivas. Pequeña hernia hiatal por deslizamiento.

Impresión:
Pequeño foco de relleno alveolar y opacidades en vidrio esmerilado en campo pulmonar izquierdo, de aspecto inflamatorio infeccioso. Ateromatosis aórtica y de vasos supraaórticos. Hernia hiatal.